TC de tórax

Hallazgos:
Se logró adecuada opacificación de la arteria pulmonar y sus ramas. No se observa defectos de llene en el árbol arterial pulmonar. Tronco de la arteria pulmonar de calibre normal. Cámaras cardiacas de tamaño conservado, con relación VD/VI < 1. Aorta de calibre normal. Placas parietales calcificadas en aorta, vasos supraaorticos y coronarias. No se observa adenopatías mediastínicos ni hiliares. No se demostró derrame pleural ni pericárdico. Árbol traqueo-bronquial principal permeable. Atelectasia parcial de lóbulos superiores, y atelectasias subsegmentarias en língula y lóbulos inferiores. Densidades lineales irregulares en segmento apicoposterior del LSI y segmento apical del LII, inespecíficas. No se observa imágenes de condensación ni nódulos sospechosos. Esqueleto torácico sin lesiones infiltrativas evidentes. Ancla metálica en la tuberosidad mayor del húmero izquierdo.

Impresión diagnóstica:
Examen sin evidencias de tromboembolismo pulmonar. Atelectasia parcial de lóbulos superiores, y atelectasias subsegmentarias en língula y lóbulos inferiores. Ateromatosis aortocoronaria y de vasos supraaorticos.